DESCRIPCIÓN DE HALLAZGOS:
Árbol traqueo-bronquial principal permeable. Pulmones adecuadamente insuflados, no se observan focos condensación ni opacidades en vidrio esmerilado. Nódulos pulmonares menores de 5 mm, en el lóbulo superior derecho y lóbulo inferior derecho, algunos calcificados de aspecto benigno y otros inespecíficos. Superficies pleurales y pericardio sin alteraciones. Corazón de tamaño normal. Calcificaciones en el plano valvular aórtico. Grandes vasos mediastínicos de trayecto y calibre normales. Mínima ateromatosis cálcica del arco aórtico y aorta descendente. No se observa linfonodos mediastínicos mayores de 10 mm en el eje menor. Esqueleto torácico sin lesiones de aspecto agresivo.

IMPRESIÓN:
Pequeños nódulos pulmonares inespecificos. Ateromatosis aórtica.